Tomografía computada de tórax
Descripción de hallazgos: Contraste adecuado de la arteria pulmonar y sus ramas. Defecto de llene en arteria del segmento lateral del lobulo medio, con oclusión completa de ésta. Defecto de llene parcial de rama del segmento lingular inferior. Defecto de llene en rama segmentaria basal posterior del lobulo inferior derecho, con oclusión completa de ésta. Focos de condensación pulmonar periféricos bilaterales, algunos de ellos en relación con las ramas arteriales ocluidas. Enfisema pulmonar. Focos de atenuación en vidrio esmerilado en ambos pulmones. Aumento de grosor del intersticio axial peribroncovascular central. Derrame pleural bilateral de gran cuantía, mayor a derecha. Cámaras cardíacas aumentadas de tamaño. Relación VD/VI menor a 1. Electrodos marcapasos en AD, VD y pared del VI a través del seno coronario. Reflujo de medio de contraste hacia vena cava inferior. Árbol tráqueo-bronquial principal permeable.
Impresión diagnóstica: Tromboembolismo pulmonar segmentaria, con focos de infarto pulmonar. Signos de congestion pulmonar cardiogénica. Enfisema pulmonar.